Tomografía computada de tórax
Hallazgos: Vía aérea central principal permeable. No identifico imágenes de condensación ni nódulos sospechosos mayores de 3 mm. Opacidades lineales y en banda en el aspecto posterior de ambos campos aspecto atelectásico. Pequeña imagen impactación mucosa en segmento apical del lóbulo superior derecho. Corazón de tamaño normal. Calcificaciones en vasos coronarios. Grandes vasos mediastínicos de calibre conservado. Algunas placas ateromatosas parcialmente calcificadas en arco y aorta descendente. Pericardio fino, sin derrame. No se observa derrame pleural. Linfonodos mediastínicos de tamaño normal. Esqueleto torácico sin lesiones destructivas evidentes.
Impresión: Ateromatosis aorto-coronaria y de vasos supraaórticos.